Hallazgos:
Árbol traqueo bronquial principal permeable. No se observan imágenes de condensación. Nódulo en vidrio esmerilado en segmento apical del lóbulo superior derecho de 5 mm (imagen 58), sin cambios. Nódulo calcificado en segmento ápico posterior del LSI.(imagen 93) y nódulo de 5 mm parcialmente calcificado en segmento basal lateral del LID (Imagen 250), de aspecto benigno. Nódulos pulmonares de 4mm en los segmento lingular superior (imagen 125) y lateral del LII (imagen 200), sin cambios. Superficies pleurales y pericardio sin alteraciones. Corazón de tamaño normal. Grandes vasos mediastínicos de calibre y trayecto conservado. No se observan linfonodos en el mediastino aumentado de tamaño. Esqueleto torácico sin lesiones destructivas. Reservorio de quimioterapia en región subclavicular izquierda con extremo distal en vena braquiocefálica.

Impresión:
Nódulos pulmonares sin cambios significativos respecto a estudio previo.